Tomografía computada de tórax

Hallazgos:
Aorta torácica de calibre y trayecto conservados en todos sus segmentos. Medidas de la aorta: Segmento Medida (mm) Anillo valvular aórtico 26 x 19 Porción sinusal 30 x 26 Unión sino-tubular 25 x 24 Aorta ascendente proximal 27 Aorta ascendente distal 24 Arco aórtico transverso 21 Arco aórtico distal 20 Istmo 19 Aorta descendente 21 Aorta infradiafragmática 18 Aorta a la altura del tronco celíaco 18 Aorta a la altura de la arteria mesentérica superior 17 Aorta a la altura de las arterias renales 16.5 Aorta infrarrenal 14.7 Tronco de la arteria pulmonar de 25 mm de diámetro. Corazón de tamaño normal. Linfonodos mediastínicos de tamaño normal. Superficies pleurales y pericardio sin alteraciones. Árbol traqueo-bronquial principal permeable. Pulmones adecuadamente insuflados, sin imágenes de condensación ni nódulos sospechosos. Áreas de vidrio esmerilado en zonas declives probablemente por fenómenos hipoventilatorios. Esqueleto torácico sin lesiones óseas traumáticas ni infiltrativas evidentes.

Impresión:
Examen sin hallazgos de significado patológico.